Hallazgos: Tráquea y bronquios principales permeables. No se observa foco de condensación ni nódulos pulmonares. Opacidad linear en segmento apical del LSD, de aspecto residual. Algunas opacidades lineares irregulares en bases pulmonares que persisten parcialmente en decúbito prono, inespecíficas. Superficie traqueal y pericárdica de aspecto normal. El diafragma izquierdo se encuentra ascendido. Grandes vasos mediastínicos de trayecto normal. El tronco pulmonar aumentado de calibre, mide 33mm. Corazón de tamaño normal. No se observa linfonodos aumentados de tamaño. No se observa lesiones óseas infiltrativas ni traumáticas evidentes. Cambios degenerativos en columna dorsal.
Impresión diagnóstica: Signos de hipertensión pulmonar. No se demostró adenopatías torácicas.